HALLAZGOS:
Árbol traqueo-bronquial principal permeable. Atelectasias subsegmentarias en LM, língula y bases pulmonares. No se observa imágenes de condensación ni nódulos sospechosos. Superficies pleurales y pericardio sin alteraciones. No hay derrame. Corazón de tamaño normal. Grandes vasos mediastínicos de trayecto y calibre normales. No se observa linfonodos mediastínicos aumentados de tamaño. Fracturas de los arcos costales 4°, 5° y 6° izquierdos, la del cuarto arco impactada en 4 mm. Leve aumento de volumen del músculo serrato izquierdo adyacente a los focos de fractura.

IMPRESIÓN:
Fracturas costales izquierdas, según lo descrito.